Hallazgos: Árbol traqueo-bronquial principal permeable. Leve engrosamiento bronquial difuso. Menor número y densidad de las opacidades en vidrio esmerilado bilaterales, persistiendo algunas opacidades perífericas en lóbulos superiores, medio y língula. pequeño foco de condensación periférico en el lóbulo medio. Pequeño foco de condensación periférica en el lóbulo medio que anteriormente presentaba densidad en vidrio esmerilado. Nódulo de 5 mm en el segmento basal lateral del lóbulo inferior izquierdo (imagen 183), sin cambios. Leve enfisema paraseptal y trazas de enfisema centrilobulillar, sin cambios. Atelectasias subsegmentarias en ambos lóbulos inferiores. Se ha resuelto el derrame pleural bilateral. Corazón de tamaño normal. Se ha resuelto el derrame pericárdico. Grandes vasos mediastínicos de trayecto y calibre normales. Placas ateromatosas parcialmente calcificadas de la aorta y vasos supraaórticos. Catéter PICC line izquierdo, con el extremo distal en la aurícula derecha, sin cambios. No se observan linfonodos mediastínicos ni hiliares aumentados de tamaño. Esqueleto torácico sin lesiones de aspecto agresivo. Foco esclerótico en el cuerpo vertebral T3, sin cambios. Hernia hiatal por deslizamiento, sin cambios. Sonda de alimentación con el extremo distal en situación infradiafragmática.
Impresión diagnóstica: Signos de regresión parcial del compromiso pulmonar, probablemente inflamatorio. Regresión del derrame pleural bilateral y pericárdico. Nódulo pulmonar izquierdo, de naturaleza indeterminada. Hernia hiatal. Ateromatosis aortocoronaria.